Tomografía computada de tórax

Hallazgos:
Pulmones sin imágenes de condensación. Nódulo sólido subpleural de 5 mm en el segmento posterior del lóbulo superior derecho (imagen 69), sin cambios. No han aparecido nuevos nódulos de carácter sospechoso. Superficies pleurales y pericardio sin alteraciones. Corazón de tamaño normal. Grandes vasos mediastínicos de trayecto y calibre normales. Calcificación cervical, sin cambios. No se han agregado adenopatías en mediastino. Persisten los linfonodos axilares derechos prominentes de 15 mm, sin cambios.. No se han agregado lesiones óseas de aspecto destructivo.

Impresión:
Control Ca testicular. Nódulo sólido en lóbulo superior derecho, estable.